TOMOGRAFÍA COMPUTADA DE TÓRAX
DESCRIPCIÓN DE HALLAZGOS: Tráquea y bronquios principales permeables. Los pequeños nódulos pulmonares sólidos y en vidrio esmerilado bilaterales, no presentan cambios. No han aparecido otros nódulos pulmonares. Superficies pleurales y pericardio sin alteraciones. Corazón de tamaño normal. Grandes vasos mediastínicos normales. Placa ateromatosa en origen de arteria subclavia izquierda sin determinar estenosis significativa. No se observan linfonodos mediastínicos aumentados de tamaño. Aumento de tamaño de la glándula tiroides, con numerosos nódulos tiroideos hipodensos, similar a estudio previo. No se observan lesiones óseas destructivas.
IMPRESIÓN DIAGNÓSTICA: Control de nódulos pulmonares sin cambios significativos. Bocio y nódulos tiroideos.